Informe de TC de tórax
Descripción de hallazgos: Árbol traqueo bronquial principal permeable. Pequeño traqueocele póstero lateral derecho. No se observan focos de condensación. Nódulo de morfología triangular en el lóbulo superior izquierd, de 3 mm (imagen 83), benigno. Nódulo de 2-3 mm basal anteromedial izquierdo (imagen 231). Nódulo 4 mm segmento basal lateral izquierdo (imagen 242). Mínimo enfisema paraseptal apical derecho. Superficie pleural sin alteraciones. Corazón de tamaño normal. No se observa derrame pericárdico. Grandes vasos mediastínicos de calibre y trayecto normales. Placas de ateromas calcificadas aórticas y de arterias coronarias. No se observan linfonodos mediastínicos aumentados de tamaño. Esqueleto torácico sin lesiones traumáticas ni infiltrativas evidentes.
Impresión diagnóstica: Pequeños nódulos pulmonares inespecíficos. Mínimo enfisema pulmonar. Ateromatosis aórtica y de arterias coronarias.